TC de tórax
Hallazgos: Tráquea de pared leve y difusamente engrosada, su lumen es tortuoso, presentando una estenosis subglotica corta de aproximadamente 70% del diámetro en su tercio medio. Parenquima pulmonar de limitada valoración por movimiento respiratorio, presenta Foco en vidrio esmerilado en segmento superior de los lóbulos inferiores. Focos de opacidades en vidrio esmerilado y opacidades reticulares de los senos costofrénicos posteriores, puede estar en contexto de hipoinsuflación. Atelectasias de los segmentos basales posteriores de ambos lóbulos inferiores Derrame pleural laminar bilateral. No se observa neumotórax. No se observa linfonodos mediastínicos aumentados de tamaño. Calcificaciones parietales de troncos supraaórticos. Grandes vasos mediastínicos de trayecto y calibre normal. Sonda en el interior del esófago con extremo distal en el estómago. Vía venosa de la yugular interna izquierda con extremo distal de la vena cava superior.
Impresión: Estenosis focal de la traquea asociada a engrosamiento difuso leve de su pared. Focos de relleno alveolar en lóbulos inferiores.